Tomografía computada de tórax

Hallazgos:
Artefacto de movimiento e hipoinsuflación, que degradan la calidad del estudio. Pulmones poco insuflados, en este contexto no identifico nódulos pulmonares mayores de 6 mm ni focos de condensación. Blandas atelectásicas subsegmentarios en ambos lóbulos inferiores. Opacidades en vidrio esmerilado en zonas declives y leve engrosamiento septal y de las cisuras, posiblemente congestivo. Opacidades pleuroparenquimatosas apicales, con algunas pequeñas calcificaciones, de aspecto cicatricial. Leve derrame pleural bilateral, sin signos de loculación. Leve derrame pericárdico. Corazón de tamaño normal. Calcificaciones en vasos coronarios. Aorta torácica de calibre normal, elongada y con placas parietales calcificadas en región sinusal, en arco y aorta descendente. Leve dilatación del tronco de la arteria pulmonar, que mide 32 mm. Vía aérea central principal permeable. Linfonodos mediastínicos menores de 10 mm. Adenopatías en cadenas mamarias internas bilaterales de hasta 7 mm. Esqueleto torácico sin lesiones agresivas evidente. Fractura con aplastamiento de un cuerpo vertebral torácico bajo, con retropulsión del segmento posterior hacia el canal medular. Nódulos tiroideos bilaterales, con uno de mayor tamaño derecha de 10 mm.

Impresión diagnóstica:
Signos de congestión pulmonar. Ateromatosis aórtica y coronaria. Dilatación de la arteria pulmonar. Leve derrame pleural bilateral y pericárdico. Adenopatías en cadenas mamarias internas bilaterales, indeterminadas. Bocio multinodular.